TC de tórax
ANTECEDENTES CLÍNICOS: hemoptisis en estudio, tabaquismo crónico. Árbol traqueo bronquial principal permeable. Focos de relleno alveolar a nivel de la língula parcialmente confluentes asociadas a imágenes de árbol en brote. Pequeño foco de condensación paracisural en el segmento anterior del lóbulo superior derecho. Las estructuras vasculares mediastínicas no presentan alteraciones. Tronco de la arteria pulmonar se observa de calibre normal. No se observa defectos de llene sugerentes de trombos endoluminales en ramas arteriales principales ni segmentarias. Calcificaciones en arterias coronarias. Electrodos marcapasos con su extremo distal en el ápex del ventrículo derecho. Calcificaciones parietales aórticas. En mediastino medio se observa dos nódulos paratraqueales izquierdos, de 2,5 cm y de 18 mm de diámetro. Su densidad y patrón de realce con contraste es similar a la del tejido tiroideo. El de mayor tamaño presenta un centro hipodenso.
Impresión: Examen negativo para TEP. Los hallazgos descritos en el parénquima pulmonar son compatibles con cuadro infeccioso. Nódulos mediastínicos paratraqueales izquierdos que podrían corresponder a tejido tiroideo ectopico o a adenopatías.